INFORME DE TC DE TÓRAX
HALLAZGOS: Árbol tráqueo-bronquial principal permeable. Opacidades en vidrio esmerilado parcheadas bilaterales, de predominio basal. No se observan imágenes de condensación ni nódulos sospechosos. Atelectasias subsegmentarias bibasales en lóbulo medio y língula. Superficies pleurales y pericardio sin alteraciones. No se observa derrame pleural. Corazón de tamaño normal. Grandes vasos mediastínicos de trayecto y calibre normal. No se observa linfonodos mediastínicos aumentados de tamaño.
IMPRESIÓN: Focos parchados peribronquiales de aumento de la densidad del parénquima pulmonar en vidrio esmerilado, hallazgo que puede corresponder a neumonia COVID-19.